TC de tórax

Descripción de hallazgos:
Árbol traqueo-bronquial principal permeable. Traquea con secreciones. No se observan imágenes de condensación. Bandas atelectásica subsegmentarias en LID y LSI. Nódulo de 3 mm en segmento anterior del lóbulo superior derecho (img 56). Superficies pleurales y pericardio sin alteraciones. No se observa derrame pleural ni neumotórax. Corazón de tamaño normal. Grandes vasos mediastínicos de trayecto y calibre normales. Aorta con calcificaciones parietales. No se observan linfonodos mediastínicos aumentados de tamaño. Rasgos de fracturas en 3°, 4° y 5° arcos costales anteriores izquierdos, sin desplazamiento significativo. Imagen hipodensa hepática de 17 mm en segmento II, posiblemente quiste. Pequeñas hernias diafragmáticas posteriores bilaterales.

Impresión:
Fracturas costales izquierdas.